Tomografía computada de tórax
Hallazgos: Examen técnicamente adecuado, con buena opacificación de la arteria pulmonar y sus ramas. No se observan defectos de llene en el árbol arterial pulmonar compatibles con trombos. Tronco de la arteria pulmonar de 26 mm de diámetro. Cámaras cardiacas de tamaño conservado, con relación VD/VI < 1. Grandes vasos mediastínicos sin alteraciones. No se observan linfonodos mediastínicos aumentados de tamaño. No se observa derrame pericárdico Árbol traqueo-bronquial principal permeable, con tubo endobronquial a 30 mm de la carina. Pulmones hipoinsuflados, con focos de relleno alveolar y vidrio esmerilado en lóbulo superior izquierdo. Condensación atelectásica de lóbulo inferior izquierdo de similar tamaño en estudio previo, ha aparecido una condensación atelectásica en el lóbulo inferior derecho. Derrame pleural izquierdo leve, de similar cuantía en estudio anterior, en este estudio se observa aumento del derrame pleural derecho también de cuantía leve. Sonda naso-enteral con extremo distal infradiafragmático. No se observan lesiones óseas traumáticas ni destructivas.
Impresión diagnóstica: Examen sin evidencias de tromboembolismo pulmonar. Opacidades de relleno alveolar del lóbulo superior izquierdo. Puede tener origen inflamatorio, infeccioso o hemorrágico dentro de otras posibilidades. Correlacionar con hallazgos clínicos. Condensaciones atelectásicas extensas de ambos lóbulos inferiores. Derrame pleural bilateral de leve cuantía.